Hallazgos:
Válvula aórtica tricúspide de velos finos no calcificados con movilidad normal. Los diámetros de la raíz aórtica son Anillo 28 Senos 37 Unión seno tubular 32. Aorta ascendente tubular 42. Arco aórtico de calibre normal, origen conjunto de arteria innominada y carótida izquierda. el origen de la subclavia izquierda es permeable. Sello proximal de la endoprótesis a nivel del arco distal, completo sin filtración a este nivel. La endoprótesis cubre hasta la unión toracoabdominal. Persiste la imagen de pequeña filtración proximal posterolateral derecha dependiente de una rama intercostal, sin cambios. Los diámetros de la aorta en el segmento de tratado con prótesis son: Proximal 33 Tercio medio 52. Distal distal 49 mm. Persiste la imagen de subexpansión de la prótesis distal con flujo reverso de medio contraste hacia el falso lumen, de magnitud similar a la del estudio previo. No hay derrame pleural ni pericárdico. Ateromatosis cálcica aórtica y arterias coronarias. El resto del estudio no ofrece cambios significativos con respecto a tomografía precedente.

Impresión:
Endoprótesis de aorta torácica con una pequeña filtración tipo II proximal y flujo reverso desde el sello distal, sin cambios significativos.